Tomografía computada de tórax

Hallazgos:
Tubo de traqueotomía en posición adecuada. Sonda transesofágica avanzada a estómago. Tráquea y bronquios principales permeables. Acentuado ascenso diafragmático. Derrame pleural bilateral de moderada cuantía . Condensación global de ambos lóbulos inferiores por atelectasia pasiva secundaria al derrame. Escasas imágenes de enfisema paraseptal. Dilatación del tronco de la arteria pulmonar. Aorta de trayecto y calibre normales.